Informe de TC de tórax

Hallazgos:
Tráquea y bronquios principales permeables. Extensos cambios fibróticos, caracterizados por la presencia de bronquiectasias, bronquiolectasias por tracción y panalización, con pérdida de la arquitectura pulmonar, de temporalidad heterogénea y distribución difusa, con predominio periférico de regiones basales, con gradiente apico basal. Áreas parcheadas de vidrio esmerilado de similar distribución a los cambios descritos, que impresiona en contexto de cambios fibróticos. Banda atelectásica del segmento apical del lóbulo superior derecho, de aspecto cicatricial. No se identifica derrame pleural. Corazón de tamaño normal. Pericardio sin alteraciones. Calcificaciones parietales del arco, vasos supraaórticos y aorta descendente. Ateromatosis coronaria. Grandes vasos mediastínicos de trayecto y calibre normal. Esqueleto torácico sin lesiones óseas de aspecto agresivo. Fractura por aplastamiento del cuerpo vertebral de L1, con compromiso del muro posterior y desplazamiento de 5 mm. En los segmentos visibles del abdomen se identifica granuloma calcificado en lóbulo hepático derecho.

Impresión:
Enfermedad pulmonar intersticial difusa fibrosante, con patrón de neumonía intersticial usual (UIP). Ateromatosis aórtica, de vasos supraaórticos y coronarias. Fractura por aplastamiento de cuerpo vertebral L1, con compromiso muro posterior.